TOMOGRAFÍA COMPUTADA DE TÓRAX

HALLAZGOS:
Raíz aórtica de morfología tricúspide. Los diámetros de la raíz aórtica son: Anillo 24 Senos 40 Unión seno tubular 34 La aorta ascendente tubular alcanza un diámetro máximo de 38 mm, sin dilataciones focales. El arco aórtico de calibre normal, presentando origen convencional de los troncos supraaórticos. Aorta descendente torácica de calibre normal, alcanza 25 mm, levemente tortuosa. Arteria pulmonar de calibre conservado. Tráquea y grandes bronquios permeables, tenues opacidades ramificadas en el lóbulo superior derecho, lóbulo medio y lóbulo inferior derecho, con aspecto de bronquiolitis. Atelectasias subsegmentarias en ambas bases pulmonares. No se demostró derrame pleural ni pericárdico.

IMPRESIÓN DIAGNÓSTICA:
Leve dilatación de la raíz aórtica con diámetro máximo 40 mm. Focos de bronquiolitis en el campo pulmonar derecho.